TC de tórax
Hallazgos: Árbol traqueo bronquial principal permeable. Opacidades en vidrio esmerilado bilaterales difusas, parcheadas, de predominio peribroncovascular, mayores en las bases, asociadas a bronquiectasias extracción y zonas de opacidades reticulares periféricas bibasales con bronquielectasias por tracción. No se observa panal. El compromiso descrito no ha variado significativamente respecto a examen previo. Múltiples imágenes de nódulos en vidrio esmerilado en ambos campos pulmonares, de predominio superior, mayores a derecha, la mayoría centrolobulillares y varios nódulos sólidos bilaterales de 7 mm, también sin variaciones. Trazas de enfisema centrolobulillar. No se observan derrame pleural. Pericardio fino. Corazón de tamaño normal. Grandes vasos mediastínicos son de trayecto normal. El tronco de la arteria pulmonar mide 27 mm. de diámetro. Ateromatosis cálcica en arco aórtico y arterias coronarias. No se observa adenopatías. No se observa lesiones infiltrativas en esqueleto torácico. Espondilosis dorsal. No se visualiza el lóbulo tiroideo derecho. En imágenes de cortes abdominales se observan múltiples lesiones hipodensas hepáticas, de aspecto quístico de
Impresión: Enfermedad pulmonar difusa con predominio de vidrio esmerilado, nódulos centrolobulillares y algunos elementos de fibrosis, cuyo patrón es sugerente de neumonitis por hipersensibilidad, estable respecto a examen previo. Como diagnóstico diferencial, considerar colagenopatía. Nódulos pulmonares bilaterales de naturaleza indeterminada, sin cambios. Ateromatosis aortocoronaria.